Informe de TC de tórax

Hallazgos:
Árbol traqueo-bronquial principal permeable. No observo imágenes de condensación ni nódulos sospechosos. Pequeños granulomas calcificados. Superficies pleurales y pericardio sin alteraciones. Corazón de tamaño normal. Grandes vasos mediastínicos de trayecto y calibre normales. Reservorio de quimioterapia en región pectoral derecha con extremo distal de su catéter en vena cava superior. No observo adenopatías. Esqueleto torácico sin lesiones traumáticas ni infiltrativas evidentes.

Impresión diagnóstica:
Examen sin evidencia de diseminación torácica.